TC de tórax
Hallazgos: Se observan defectos de llene en la circulación pulmonar, compatibles con trombos, que comprometen el arco anterior, rama para el segmento anterior del lóbulo superior, arteria para el lóbulo inferior derecho, segmento anterior del lóbulo superior izquierdo, língula y arteria para el lóbulo inferior izquierdo. El tronco de la arteria pulmonar mide 2.7 cm. No se visualizan signos de sobrecarga ventricular derecha. Aorta y grandes vasos supraaórticos de calibre y configuración normal. Tráquea y bronquios principales permeables y de calibre conservado. No se observan masas pulmonares. Nódulo de 7 mm en el segmento lateral del lóbulo inferior izquierdo. Aumento de la densidad en vidrio esmerilado bilateral, de predominio cortical y de distribución parcheada, asociado a algunas opacidades lineales subcorticales, con aspecto de una enfermedad intersticial. Superficies pleurales normales.
Impresión: Hallazgos compatibles con tromboembolismo pulmonar, sin signos de hipertensión ni disfunción ventricular derecha. Nódulo pulmonar en el lóbulo inferior izquierdo de aspecto tomográfico indeterminado. Signos de enfermedad pulmonar intersticial, que podría corresponder a una enfermedad pulmonar intersticial relacionada al uso de tabaco o a una neumonia intersticial inespecífica.